DESCRIPCIÓN DE HALLAZGOS: Tráquea y bronquios principales permeables. Pulmón izquierdo disminuido de volumen, secundario a hernia diafragmática anterolateral izquierda con anillo de aproximalmente 64 mm, que contiene tejido adiposo, colon transverso, el segmento proximal del colon descendente, mesocolon y epiplón, ocupando aproximadamente un cuarto de la cavidad torácica izquierda. Las asas no presentan signos de complicación. La porción evaluable del diafragma presenta áreas de marcado adelgazamiento, especialmente en la región posteromedial. Finas atelectasias subsegmentarias en lóbulo medio. No se observa nódulos pulmonares sospechosos. Pleura y pericardio sin alteraciones. Corazón de tamaño normal. Grandes vasos mediastínicos de calibre y trayecto normales. No se observa linfonodos mediastínicos e hiliares mayores a 10 mm. No se observa lesiones óseas destructivas. Cálculos calcificados en el lumen vesicular.
IMPRESIÓN: Hernia diafragmática anterior izquierda según lo descrito. Colelitiasis.